TC de tórax

Descripción de hallazgos:
Adecuado contraste de la arteria pulmonar y sus ramas, no se observa defectos de llene sugerentes de trombos. Tronco de la arteria pulmonar de calibre normal. Corazón de tamaño normal, no se observa derrame pericárdico. Aorta torácica de calibre normal. No se identifica adenopatías mediastínicas. Hernia hiatal por deslizamiento, con fondo gástrico ascendido al tórax. Derrame pleural laminar bilateral. Vía aérea principal permeable. No se observa focos de condensación ni nódulos pulmonares sospechosos. Bandas atelectásicas bibasales de predominio izquierdo. Esqueleto torácico sin lesiones infiltrativas. Neumoperitoneo leve, en contexto postquirúrgico.

Impresión:
Sin evidencias de tromboembolismo pulmonar. Derrame pleural laminar bilateral. Hernia hiatal.